Hallazgos: Árbol tráqueo-bronquial principal permeable. Aorta permeable, con aumento de calibre de la aorta ascendente, mide 44 mm de diámetro. Arteria pulmonar de calibre normal. Pulmones bien insuflados, sin imágenes de condensación. No se observa derrame pleural. No se observa linfonodos mediastínicos aumentados de tamaño. Corazón de tamaño normal. Calcificaciones en el plano valvular aortico. Múltiples lesiones escleróticas en esternon, cuerpos y elementos posteriores vertebrales, escapulas, cabezas humerales y arcos costales, destacando dos masas sólidas parcialmente calcificadas en relación al 7mo arco costal derecho de aproximadamente 73 x 46 mm y al 5to arco costal izquierdo, de 69 x 43 mm, que improntan el parenquima pulmonar adyacente.
Impresión: Masas solidas costales bilaterales y múltiples imágenes osteoblasticas costales, esternales, escapulares y humerales de aspecto metastásico. Dilatación de aorta ascendente. INFORME PACIENTE PROTOCOLO SEGÚN RECIST LESIONES TARGET No Hay LESIONES NO TARGET Nº Órgano Subsitio 1 7o arco costal derecho arco lateral Presente X Ausente Ä 2 5o arco izquierdo arco posterior Presente X Ausente Ä 3 Hueso difuso Presente X Ausente Ä 4 Presente Ä Ausente Ä 5 Presente Ä Ausente Ä 6 Presente Ä Ausente Ä 7 Presente Ä Ausente Ä 8 Presente Ä Ausente Ä 9 Presente Ä Ausente Ä 10 Presente Ä Ausente Ä